Hallazgos:
Tráquea y bronquios principales permeables, con algunas imágenes de contenido endoluminal en ramas bronquiales para segmentos basales de los lóbulos inferiores. Tubo traqueal con extremo distal a 30 mm de la carina. Pequeños focos de condensación y vidrio esmerilado predominantemente peribroncovasculares en ambos lóbulos superiores y en segmentos insuflados del lóbulo inferior derecho. Engrosamiento septal liso difuso y del plano cisural, como signos de congestión pulmonar. Atelectasia parcial del lóbulo inferior derecho y lobar inferior izquierda. Leve a moderado derrame pleural bilateral, con densidad liquida. Leve derrame pericárdico. Corazón de tamaño normal. Calcificaciones el plano valvular aórtico y del anillo mitral. Calcificaciones en vasos coronarios. Grandes vasos mediastínicos de trayecto y calibre normales. Placas ateromatosas calcificadas en aorta y vasos supraaórticos. Como variante anatómica la arteria vertebral izquierda nace del arco aórtico. No se observa linfonodos mediastínicos mayores de 10mm tamaño. Esqueleto torácico sin lesiones traumáticas ni destructivas evidentes. Cambios degenerativos de la columna dorsal. Dos sondas enterales con extremos distales avanzadas al abdomen. Catéter venoso central izquierdo con extremo distal en vena cava superior. Glándula tiroides de aspecto heterogéneo, con aumento de tamaño del lóbulo izquierdo y con presencia de nódulos de hasta 10 mm y pequeñas calcificaciones. Cambio de aspecto edematoso del tejido celular subcutáneo toracoabdominal.

Impresión:
Pequeños focos de condensación y en vidrio esmerilado bilaterales que pudieran ser de origen inflamatorio-infeccioso. Parece menos probable origen congestivo. Signos de congestión pulmonar. Leve a moderado derrame pleural bilateral con atelectasia de ambos lóbulos inferiores y algunas imágenes de contenido endobronquial. Leve derrame pericárdico. Ateromatosis aortocoronaria y de vasos supraaórticos. Bocio nodular.